TC de tórax

Hallazgos:
Vía aérea central permeable. En el foco de condensación del segmento medial del lóbulo medio se ha hecho evidente una amplia cavitación comunicada a la vía aérea, y también han aumentado el grado de cavitación de una opacidad nodular en el lóbulo inferior derecho. Persiste un nódulo parcialmente calcificado de similar tamaño en lóbulo superior izquierdo. Tenues opacidades en vidrio esmerilado en el lóbulo superior derecho sin cambios. Atelectasia parcial de lóbulos inferiores. Leve derrame pleural bilateral. Leve derrame pericárdico. Calcificación leve a moderada de la aorta y arterias coronarias.

Impresión:
Extensa cavitación de un foco de condensación, y opacidad nodular cavitaria en el campo pulmonar derecho, como principales diagnósticos diferenciales a considerar neumonía necrotizante y vasculitis granulomatosa. Leve derrame pleural bilateral en aumento. Leve derrame pericárdico. Nódulo pulmonar de lóbulo superior izquierdo estable.